Informe de TC de tórax
Hallazgos: Tráquea y bronquios principales permeables. Estructuras vasculares mediastínicas de trayecto y calibre normales. No se observa linfonodos mediastínicos aumentados de tamaño. Dilatación del tronco de la arteria pulmonar (34 mm). Corazón de tamaño normal. No se observa derrame pericárdico. Calcificación en arteria coronaria DA. Extensas áreas de atenuación en vidrio esmerilado bilaterales, comprometiendo todos los lóbulos pulmonares. En los lóbulos inferiors se suman focos de condensación , con algunos elementos sugerentes de organización (dilatación y distorsión de estructuras bronquiales, patrón perilobulillar, distribución peribroncovascular y periférica). No se observa derrame pleural.
Impresión: Neumonía multifocal con patrón compatible con COVID 19 Dilatación del tronco de la arteria pulmonar.